TC DE TÓRAX
HALLAZGOS: Árbol traqueo bronquial principal permeable. Pequeñas bandas parenquimatosas densas retráctiles en el lóbulo superior izquierdo, de aspecto cicatricial. No se observa imágenes de condensación, ni nódulos sospechosos. Pequeños nodulillos de hasta 4 mm en el lóbulo superior izquierdo. Superficies pleurales y pericardio sin alteraciones. Corazón de tamaño normal. Aorta y arteria pulmonar de calibre y trayecto conservado. Pequeñas placas de ateromas calcificadas en el arco aórtico. No se observa linfonodos mediastínicos aumentados de tamaño. Espondilosis dorsal. Esqueleto torácico sin lesiones traumáticas ni infiltrativas evidentes. Tiroides aumentada de tamaño, con nódulos bilaterales de hasta 19 mm a izquierda, el que se extiende discretamente el mediastino superior.
IMPRESIÓN: Ateromatosis aórtica. Bocio nodular.